INFORME DE TC DE TÓRAX
HALLAZGOS: Árbol traqueo-bronquial principal permeable. Pulmones adecuadamente insuflados. Se observan bronquiectasias cilindricas en el segmento anterior del lóbulo superior derecho. No identifico imágenes de condensación ni nódulos. Atelectasias subsegmentarias en segmento anterior del lóbulo superior derecho, língula y segmento basal posterior izquierdo. Superficies pleurales lisas sin derrame pleural. Grandes vasos mediastínicos sin alteraciones. Linfonodos mediastínicos de tamaño normal. Corazón de tamaño normal. Pericardio con derrame leve.
IMPRESIÓN: No se identifican elementos de diseminación toracica de su enfermedad de base. Bronquiectasias segmento anterior del lóbulo superior derecho. Atelectasias subsegmentarias.